HALLAZGOS: Válvula aórtica tricúspide, con moderada calcificación de sus velos y comisuras, de movilidad limitada. Medidas de la raíz aórtica: Anillo: 22,1 x 18,0 mm. Área 3,02 mm². Perímetro del anillo: 6,38cm. Porción sinusal mide 26,3 x 25,6 x 25,2 mm. Altura del anillo a la coronaria izquierda es de 11,3 mm y a la coronaria derecha 13 mm. En unión seno tubular mide 23,9 x 24,2 mm. Aorta ascendente tubular alcanza 26,5 x 24,7 mm. Vasos Iliofemorales En el eje ilio femoral derecho el diámetro mínimo es de 5,5 mm a nivel de la arteria femoral común, la cual presenta escasas placas ateromatosas calcificadas, sin identificar estenosis significativas. La arteria ilíaca externa presenta algunas placas ateromatosas calcificadas que no determinan estenosis relevantes. No se observa tortuosidad significativa en el segmento ilíaco. El diámetro mínimo en el eje ilio femoral izquierdo es de 5,9 mm en segmento femoral común. No se identifican placas calcificadas parietales, ni tampoco áreas de estenosis. No se observa tortuosidad significativa en el segmento ilíaco. Vasos supraaórticos Troncos supraaórticos permeables y de calibre conservado. Con escasas placas de ateroma calcificadas en el tronco braquiocefálico y arteria subclavia izquierda, sin determinar estenosis significativas. Calcificaciones parietales aórticas con compromiso de la raíz, la aorta ascendente, el arco y aorta descendente. El nacimiento de arterias coronarias es normal, con dominancia derecha. Ateromatosis de arterias coronarias. Corazón de tamaño normal. No se observan trombos intracavitarios. Calcificaciones y engrosamiento en el plano valvular mitral. Vía aérea principal permeable. Bronquiectasias en el segmentos anterior del lóbulo superior derecho y língula, algunos con focos de impactación mucosa. Moderado enfisema pulmonar de predominio centrolobulillar. No se observan focos de condensación ni nódulos pulmonares sospechosos. No se identifica derrame pleural. Pequeña hernia de Bochdalek izquierda. Grandes vasos mediastínicos de calibre conservado. Tronco de la arteria pulmonar de calibre normal, mide 24 mm. En territorio vascular pulmonar no se observan evidentes defectos de llene que sugieran trombos. No se identifica adenopatías mediastínicas. Hígado de tamaño normal, sin lesiones focales. Colecistectomizada. Vía biliar prominente. Páncreas, bazo y glándulas suprarrenales normales. Dos pequeñas lesiones redondeadas renales izquierdas, la mayor de 10 mm, de aspecto quístico. Vejiga distendida, sin imágenes patológicas. El tubo digestivo no se observan engrosamientos parietales o dilatación. Lesión esclerótica con engrosamiento trabecular , que compromete el aspecto posterolateral izquierdo del cuerpo de C7 y elementos posteriores, de aspecto indeterminado. Cambios degenerativos en columna lumbar baja. Tornillos de latarjet en cabezas humerales.
IMPRESIÓN: Valvulopatía aórtica y mitral. Ateromatosis aortocoronaria. Estenosis de arteria ilíaca común derecha. Enfisema pulmonar. Bronquiectasias mayores a derecha. Quistes renales.